TOMOGRAFÍA COMPUTADA DE TÓRAX
HALLAZGOS: Árbol traqueo-bronquial principal permeable, con leve y difuso engrosamiento parietal bronquial. Pulmones adecuadamente insuflados, sin imágenes de condensación. Pequeño nódulo de 2 mm en el segmento anterior del lóbulo superior derecho (imagen 112), inespecífico, sin cambios, posiblemente impactación mucosa. No se observa otros nódulos. Superficies pleurales y pericardio sin alteraciones. Corazón de tamaño normal. Grandes vasos mediastínicos de trayecto y calibre normales. Algunas placas ateromatosas calcificadas en la aorta. No se observan linfonodos mediastínicos aumentados de tamaño. Esqueleto torácico sin lesiones. Reservorio pectoral derecho con extremo de catéter en vena cava superior.
IMPRESIÓN: Examen sin evidencias de diseminación secundaria al tórax. Ateromatosis aórtica.